Informe de TC de tórax

Hallazgos:
Arbol traqueobronquial principal permeable. Grandes vasos mediastínicos de calibre y trayecto normal. Adenopatías descritas previamente a nivel subcarinal, paratraqueal izquierda e hiliar derecha, impresionan disminuidas de tamaño, con diámetros dentro de límites normales. Masa principal ubicada en el segmento basal anterior derecho, mide 2,2 x 1,1 cm en sus principales ejes, mantiene mínimo contacto con la superficie pleural, nódulo satélite de 13 x 6 mm, sin cambios. Nódulo espiculado apical derecho parcialmente calcificado y nódulo lingular superior sin cambios con respecto a examen previo. Nódulos calcificados en segmento apico posterior del lóbulo superior izquierdo, sin cambios. Corazón de tamaño normal. No se observa derrame pericárdico. No se observa derrame pleural ni neumotórax. Mastectomía izquierda.

Impresión:
Control de Neoplasia pulmonar en tratamiento, con leve disminución de lesión primaria y estabilidad del resto de lesiones. No se evidencia aparición de nuevas lesiones.